TC de tórax
Hallazgos: Artefacto por movimiento respiratorio. La tráquea y en bronquio principal derecho presentan secreciones hipodensas, que se extienden a los segmentos basales posterior y lateral del lóbulo inferior derecho, ocupando casi completamente su lumen. Moderado engrosamiento bronquial en los lóbulos inferiores. Foco de condensación-atelectasia en el segmento basal posterior y lateral del lóbulo inferior derecho. Atelectasias subsegmentarias bibasales. Opacidades en vidrio esmerilado focales en ambos lóbulos superiores y lóbulo medio. No se identifica nódulos pulmonares de aspecto sospechoso. Pleura y pericardio sin alteraciones. Corazón de tamaño normal. Grandes vasos mediastínicos de trayecto calibre normales. Ateromatosis aortocoronaria. No se observa linfonodos mediastínicos ni hiliares mayores de 10 mm. No se identifican lesiones óseas traumáticas ni de aspecto agresivo. Nódulos tiroideos hipodensos de hasta 16 mm a izquierda.
Impresión diagnóstica: Foco de condensación basal derecho con signos de obstrucción bronquial por secreciones. Opacidades en vidrio esmerilado en lóbulos superiores, de aspecto inflamatorio - infeccioso. Ateromatosis aortocoronaria. Nódulos tiroideos.